TC DE TÓRAX
DESCRIPCIÓN DE HALLAZGOS: Vía aérea central permeable. Parénquima pulmonar sin alteraciones, no se observan condensaciones ni nódulos mayores de 4 mm. Pequeño granuloma calcificado de 3 mm en el lóbulo medio. Leve derrame pleural bilateral asociado a atelectasias lineales basales bilaterales. Corazón aumentado de tamañoa expensas de las cavidades izquierdas. Pericardio sin alteraciones. Aorta ascendente mide 29 mm y la descendente 26 mm. El tronco de la arteria pulmonar de diámetro aumentado, mide 32 mm de diámetro mayor. Mínimas placas ateromatosas calcificadas en arco aórtico. Catéter venoso central ingresando por vena subclavia derecha con extremo distal en vena cava superior. Osteopenia, focos de esclerosis ósea, ensanchamiento y alteración de la arquitectura ósea y de uniones costo-condrales bilaterales que impresiona en el contexto de secuelas de una osteodistrofia renal.
IMPRESIÓN DIAGNÓSTICA: Leve derrame pleural bilateral. Aumento del diámetro de la arteria pulmonar. Mínimo ateromatosis aórtica. Signos de osteodistrofia renal bilateral.